Informe de TC de tórax
Descripción de hallazgos: Árbol tráqueo bronquial permeable. Opacidades reticulares periféricas, principalmente localizadas en lóbulos inferiores, lóbulo medio y língula, asociadas a bronquiolectasias por tracción, sin cambios significativos con respecto al examen anterior. Algunos lobulillos secundarios de menor densidad parenquimatosa que corresponden a atrapamiento aéreo, configurando un patrón en mosaico sin cambios. Persisten escasos nódulos centro lobulillares periféricos en lóbulos superiores. Leve engrosamiento pleural derecho de similar cuantía que en examen previo. Material quirúrgico en relación a lóbulo medio, sin cambios. No se observa derrame pleural ni pericárdico. Grandes vasos mediastínicos de calibre y trayecto conservado, con algunas placas ateromatosas calcificadas de la pared aórtica. Corazón de tamaño conservado. Dispositivo marcapasos y sus electrodos en similar posición que el examen previo. No se observan linfonodos mediastínicos mayores a 10 mm. Fracturas antiguas de arcos anteriores de 2°, 3° y 4° costillas derechas. Persiste el aumento de tamaño de la glándula tiroides.
Impresión: Enfermedad pulmonar intersticial con fibrosis con aspecto de neumonitis por hipersensibilidad crónica, sin cambios significativos respecto al examen anterior.